TC de tórax
Descripción de hallazgos: Árbol traqueobronquial principal permeable. Pequeña imagen de impactación mucosa en segmento posterior del lóbulo superior derecho, Ascenso del hemidiafragma derecho, asociado a banda atelectásica adyacente y opacidad paracisural en lóbulo medio de aspecto atelectásico. No se observan focos de condensación ni nódulos mayores de 3 mm. Pequeño nódulo de 2 mm en segmento posterior del lóbulo superior derecho, sin cambios respecto a tomografía previa. Superficies pleurales y pericardio sin alteraciones. Grandes vasos mediastínicos de trayecto y calibre normal. Corazón de tamaño normal. No se observa linfonodos mediastínicos ni axilares de tamaño aumentado. Esqueleto torácico sin lesiones traumáticas ni infiltrativas evidentes. Reservorio de quimioterapia en región pectoral derecha, con extremo distal de su catéter insinuado en aurícula derecha. Calcificación en el plano de la glándula mamaria izquierda
Impresión diagnóstica: Pequeño nódulo derecho, sin cambios.